Informe de TC de tórax

Hallazgos:
Aorta torácica de calibre y trayecto conservados en todos sus segmentos. Tronco de la arteria pulmonar de 27 mm de diámetro. Corazón de tamaño normal. Stent metálico en ADA. Linfonodos mediastínicos de tamaño normal. Superficies pleurales y pericardio sin alteraciones. Árbol traqueo-bronquial principal permeable. Pulmones adecuadamente insuflados, sin imágenes de condensación. Nódulos pulmonares menores de 4 mm, sin cambio respecto a estudio previo. Esqueleto torácico sin lesiones.

Impresión diagnóstica:
Examen sin evidencia de síndrome aórtico agudo torácico. Pequeños nódulos pulmonares de naturaleza indeterminada, sin cambios.